Informe de TC de tórax
Descripción de hallazgos: Árbol traqueobronquial principal permeable. Áreas de vidrio esmerilado y algunos pequeños focos de condensación en ambos lóbulos inferiores, de menor extensión y densidad con respecto estudio previo. Superficies pleurales y pericardio sin alteraciones. Corazón de tamaño aumentado con dilatación de ambas aurículas sin variación significativa. Dilatación del tronco de la arteria pulmonar, mide 42 mm, de mayor tamaño con respecto estudio previo. Dilatación aneurismática de la aorta ascendente de 40 sin cambios. No se identifican linfonodos mediastínicos mayores de 10 mm. No se observan lesiones óseas de aspecto agresivo.
Impresión diagnóstica: Regresión de los cambios neumónicos evidenciados en el estudio previo. Dilatación del tronco arteria pulmonar, que muestra contexto de hipertensión pulmonar, de mayor magnitud respecto estudio previo. Resto del estudio sincambios.